Tomografía computada de tórax
Hallazgos. Vía aérea principal permeable. No se observan imágenes de condensación ni nódulos mayores de 5 mm. Nódulo calcificado en lóbulo superior derecho, benigno. Grandes vasos mediastínicos de calibre y trayecto normales. Placas ateromatosas parcialmente calcificadas en aorta descendente y arteria subclavia izquierda. Pericardio sin alteraciones. No se observa derrame pleural. Corazón de tamaño normal. No se observan adenopatías mediastínicas. Esqueleto torácico sin lesiones de aspecto infiltrativo ni destructiva.
Impresión diagnóstica: Ateromatosis aórtica.